TC DE TÓRAX
DESCRIPCIÓN DE HALLAZGOS: Examen técnicamente adecuado, con buena opacificación de la arteria pulmonar y sus ramas. No se observan defectos de llene en el árbol arterial pulmonar compatibles con trombos. Tronco de la arteria pulmonar de 25 mm de diámetro. Cardiomegalia a expensas de cavidades izquierdas. Relación VD/VI < 1. Calcificación de las válvulas mitral y aórtica. Pericardio sin alteraciones. Grandes vasos mediastínicos sin alteraciones. La aorta ascendente mide 34 mm y la descendente mide 30 mm, con placas ateromatosas calcificadas. Adenopatía paratraqueal izquierda de 12 mm. No se observan linfonodos mediastínicos aumentados de tamaño. Derrame pleural derecho laminar. Árbol traqueo-bronquial principal permeable. Extenso vidrio esmerilado parcheado, bilateral, simétrico y con leve predominio en lóbulos inferiores y segmentos posteriores , asociado a engrosamiento del intersticio periférico sugerente de edema pulmonar. Esqueleto torácico sin lesiones. Hernia hiatal. Aneurisma de la arteria esplénica calcificado.
IMPRESIÓN DIAGNÓSTICA: Examen sin evidencias de tromboembolismo pulmonar. Cardiomegalia asociado a signos de congestión pulmonar compatibles con edema pulmonar Adenopatía mediastínica. Calcificación de válvulas mitral y aórtica. Derrame pleural derecho laminar. Ateromatosis aórtica. Hernia hiatal. Aneurisma de la arteria esplénica calcificado.